Tomografía computada de tórax

Hallazgos:
Se logra adecuado contraste a nivel de arteria pulmonar y ramas segmentarias. No se observan defectos de llene sugerentes de trombos. Arteria pulmonar a nivel de la bifurcación de calibre normal, mide 26 mm Cámaras cardiacas de tamaño normal, sin desviación de septo y con relación VD/VI menor a 1. Árbol tráqueo-bronquial principal permeable. Endoprótesis a nivel del arco aórtico con extremo proximal distal a la arteria carótida común izquierda y su extremo distal se ubica a la altura del disco intervertebral T9. Trombosis parcial del tercio proximal de la arteria subclavia izquierda. No se observan flap de disección, hematoma intramural ni ulcera penetrante.. Dilatación de la arteria subclavia derecha alcanzando un diámetro de aproximadamente 1,8 cm. Pulmones bien insuflados, se observan atelectasias lineales subsegmentarias basales derechas. No se observa derrame pleural. No se observa linfonodos mediastínicos aumentados de tamaño.

Impresión:
Control de endoprotesis aortica, sin evidencias de complicación. Trombosis parcial del origen de la arteria subclavia izquierda. Dilatación aneurismática de la arteria subclavia derecha. Atelectasias subsegmentarias basales derechas.